Tomografía computada de tórax
Descripción de hallazgos: Examen limitado por adquisición en espiración. Vía aérea principal permeable. No se observa focos de condensación. Atelectasia parcial de los lóbulos inferiores, de mayor cuantía a derecha. No se observa nódulos de carácter sospechoso. Grandes vasos mediastínicos permeables y de calibre conservado. Corazón de tamaño normal, no se observa derrame pericárdico. Derrame pleural laminar izquierdo. No se observaron adenopatías. Varices en el esófago distal. Catéter central yugular izquierdo con extremo distal en unión cavo atrial. Sin lesiones óseas de carácter agresivo.